Descripción de hallazgos:
Árbol traqueo-bronquial principal permeable. No se observan imágenes de condensación. Pequeño nódulo de 3mm en el segmento lateral del LM subpleural, sin cambios.(imagen 88). Superficies pleurales y pericardio sin alteraciones. Corazón de tamaño normal. Aumento de calibre de la raíz aórtica, a nivel de la región sinusal hasta 41 mm. No se observan linfonodos mediastínicos aumentados de tamaño. Reservorio de quimioterapia pectoral izquierdo, con catéter con extremo distal en la vena yugula interna ipsilateral, la cual se encuentra disminuida de calibre y tras la inyección de contraste no se representa. Esqueleto torácico sin lesiones traumáticas ni infiltrativas evidentes.

Impresión diagnóstica:
Pequeño nódulo pulmonar derecho sin cambios respecto a examen previo. Dilatación de la raíz aórtica. Signos de trombosis crónica yugular interna izquierda.